TC de tórax

Hallazgos:
Cambios postquirúrgicos de reconstitución de tránsito con una asa intestinal ascendida al mediastino anterior en situación retroesternal. Adyacente al asa ascendida se identifican burbujas aéreas y una colección líquido aérea, que mide aproximadamente 6 x 1,5 cms en sus diámetros axiales, con una extensión cefalocaudal de 5,3 cms. Asocia aumento de atenuación del tejido adiposo epipericárdico. Árbol traqueo-bronquial principal permeable, con secreciones mucosas traqueobronquiales y ocupación endoluminal en bronquio lobar inferior izquierdo, con atelectasia casi completa del LII. Bronquiectasias y bronquiolectasias bilaterales, mayores en lóbulos inferiores y lóbulo medio. Nódulos peribronquiales y pequeños focos nodulares de relleno alveolar que comprometen principalmente los segmentos superior y basal posterior del lóbulo inferior derecho y segmento medial de la língula. Existen otro pequeño foco nodular de relleno alveolar en segmento apical del lóbulo superior derecho (imagen 74). Engrosamiento de algunos septos no categóricamente irregular, particularmente en lóbulos inferiores y en segmento medial del lóbulo medio. Áreas de vidrio esmerilado en segmento superior del lóbulo inferior izquierdo, posiblemente en relación al derrame pleural. Enfisema centrolobulillar confluente y paraseptal leve de predominio en lóbulos superiores. Moderado derrame pleural izquierdo, de densidad líquida y sin signos de loculación. Corazón de tamaño normal. Calcificaciones extensas en vasos coronarios. Tronco de la arteria pulmonar de calibre normal. Dilatación del arco aórtico distal, con calibre de 36 mm. Restantes segmento de la aorta torácica de calibre conservado. Placas ateromatosas mixtas en el arco aórtico y aorta descendente. en aorta descendente. No se observan adenopatías mediastínicas, hiliares ni axilares. Esqueleto torácico sin lesiones infiltrativas evidentes. Cifosis dorsal acentuada. Espondilosis dorsal.

Impresión diagnóstica:
Colección hidroaérea retroesternal y neumomediastino adyacente al asa intestinal de reconstitución de tránsito ascendida al mediastino. Pequeños focos de relleno y nódulos peribronquiales multifocales de aspecto inflamatorio-infeccioso (bronquiolitis infecciosa). Tapón mucoso en bronquio para el lóbulo inferior izquierdo, con atelectasia lobar casi completa. Derrame pleural izquierdo moderado, sin signos de loculación. Moderado enfisema pulmonar. Bronquiectasias bilaterales y cambios inflamatorios de la vía aérea. Engrosamiento de los septos que se sugiere controlar. ¿Congestión linfática, linfangitis carcinomatosa?. Ateromatosis aortica y coronaria. Leve dilatación del arco aórtico distal.